Tomografía computada de tórax

Hallazgos:
Árbol tráqueo-bronquial principal permeable. Discreta disminución de los focos de densidades en vidrio esmerilado bilaterales. Sin embargo han evolucionado a focos de mayor densidad o condensación parcheada, más evidentes en el segmento anterior del lóbulo superior izquierdo y en el segmento superior del lóbulo inferior izquierdo ¿organización? No se observa derrame pleural. No se observa linfonodos mediastínicos aumentados de tamaño. Corazón de tamaño normal. Calcificaciones en arterias coronarias. Grandes vasos mediastínicos de trayecto y calibre normal. Calcificaciones en pared aórtica. Catéter venoso yugular interno izquierdo con extremo distal en una rama de la vena subclavia izquierda, posiblemente la vena pericardiofrénica, donde se observa algunas burbujas de aire en el tejido adiposo mediastinal adyacente.

Impresión:
Leve regresión de las opacidades pulmonares bilaterales en vidrio esmerilado con evolución a focos de condensación izquierdos puede estar en contexto su evolución natural o algún grado de organización. Catéter venoso central izquierdo con extremo en relación a rama menor de la vena subclavia, asociado a mínimo neumomediastino. Ateromatosis aórtica y coronaria.